Hallazgos: Árbol traqueo bronquial principal permeable. Pulmones sin imágenes de condensación ni nódulos sospechosos mayores de 3 mm. Superficies pleurales y pericardio sin alteraciones. Corazón de tamaño normal. Calcificaciones en vasos coronarios. Aorta torácica y troncos vasculares supraaórticos permeables, con placas calcificadas parietales. Restantes grandes vasos mediastínicos de trayecto y calibre conservados. No se observan linfonodos mediastínicos aumentados de tamaño. Pequeño linfonodo prevascular de 4 mm, inespecífico. Esqueleto torácico sin lesiones infiltrativas evidentes. Tiroides aumentada de tamaño, con nódulos bilaterales, el mayor de 13 mm a izquierda y otro a derecha con pequeña calcificación. Incidentalmente en abdomen se observan signos de daño hepático crónico con hipertensión portal caracterizado por esplenomegalia, shunt esplenorenales y várices del fondo gástrico y esofágicas. Lesión focal hepática del segmento VI conocida (hepatocarcinoma).
Impresión: Estudio torácico sin evidencia de diseminación de primario conocido. Ateromatosis aortocoronaria. Bocio nodular.